Tomografía computada de tórax
Antecedentes clínicos de Ca testicular no seminoma. Orquiectomía derecha. Se dispone de tomografía computada previa del día 10 de septiembre del 2018 para comparar. Hallazgos. Tráquea y bronquios principales de calibre normal, permeable. Pequeños nódulos pulmonares bilateral no mayor de 3 mm, que no han variado de tamaño respecto del control previo. No se han agregado nuevas lesiones nodulares pulmonares ni áreas de condensación. No hay evidencias de derrame pleural. Corazón de tamaño normal. Arteria pulmonar de calibre normal. Aorta de calibre y trayecto conservado. Tronco vasculares supraaórticos sin alteraciones. Tiroides sin cambios. Timo sin lesiones. No se han agregado lesiones óseas.
Impresión: Control Tu testicular. Pequeños nódulos pulmonares estables. No hay variaciones significativa respecto del control previo.